TC de tórax
Hallazgos: Se logra adecuada concentración del medio de contraste a nivel del tronco de la arteria pulmonar, el que alcanza los 26 mm de diámetro. No se identifican defectos de llenado endoluminal sugerente de trombo en relación al tronco de la arteria pulmonar ni sus ramas. La aorta ascendente alcanza un diámetro de 39 mm y la aorta descendente de 24 mm, con pequeñas placas parietales ateromatosas cálcicas a nivel del cayado. En relación a éste último, distal a la emergencia de la arteria subclavia izquierda, se identifica placa ateromatosa hipodensa no calcificada, de 25 mm de longitud total, con área pediculada de 16 mm. El tronco celíaco, arteria mesentérica superior se encuentran de calibre conservado y permeables. Árbol tráqueo-bronquial principal permeable. Pulmones bien insuflados, sin imágenes de condensación. Nódulo de 4 mm en segmento lateral del lóbulo medio. No se observa derrame pleural. No se observa linfonodos mediastínicos aumentados de tamaño. Corazón de tamaño normal.
Impresión diagnóstica: Examen negativo para disección o hematoma intramural aórtica. Ateromatosis aórtica, con placa a nivel de cayado. Nódulo pulmonar del lóbulo medio, de naturaleza indeterminada.